Tomografía computada de tórax
Descripción de hallazgos: El tronco de la arteria pulmonar y sus ramas presenta adecuada opacificación tras la administración de medio de contraste. No se identifica defectos de llenado endoluminales en forma bilateral. El tronco de la arteria pulmonar mide 26 mm de diámetro. La relación ventrículo derecho-izquierdo es menor a 1. Aorta torácica y principales ramas de calibre conservado y permeable. No se observa linfonodos mediastínicos mayores de 10 mm de diámetro. Corazón de tamaño conservado. No se identifica derrame pericárdico. En el segmento basal posterior del lóbulo superior derecho inmediatamente por sobre la cisura menor se identifica una imagen de condensación asociada a discreto engrosamiento peribroncovascular central. Bandas atelectásicas subsegmentaria basal derecha. No se identifica derrame pleural. En segmentos visibles del abdomen se identifica una lesión hipodensa redondeada de bordes mal delimitados que mide aproximadamente 10mm ubicada en el segmento III.
Impresión: Examen negativo para TEP. Foco de condensación en el segmento posterior del lóbulo superior derecho. Pequeña lesión hipodensa hepática de naturaleza indeterminada. Se sugiere evaluar en forma dirigida.